Informe de TC de tórax

Descripción de hallazgos:
Vía aérea principal permeable. Leve engrosamiento difuso de las paredes bronquiales. Focos de condensación que comprometen gran parte de los lóbulos inferiores. No se observa nódulos pulmonares de carácter sospechoso. No se identifica derrame pleural. Grandes vasos mediastínicos de calibre conservado. Calcificaciones parietales en la aorta. Catéter central izquierdo con extremo distal en vena cava superior. No se visualiza la vena yugular interna derecha y hay desarrollo de colaterales venosas en la pared torácica superior derecha. Corazón de tamaño normal. Calcificación del anillo mitral. No se observa derrame pericárdico. No se observa adenopatías mediastínicas. Cambios quirúrgicos en la región cervical inferior, con un drenaje, aumento de densidad de las partes blandas y algunas burbujas de gas. Clips metálicos en el plano cutáneo. Alteración difusa de la densidad ósea, con algunas lesiones expansivas costales bilaterales, acuñamientos vertebrales múltiples y fractura no desplazada del cuerpo esternal distal, posiblemente en contexto de enfermedad renal crónica.

Impresión:
Focos de condensación de lóbulos inferiores. Ateromatosis aórtica. Signos de trombosis venosa crónica yugular derecha.